Tomografía computada de tórax
Hallazgos: No se observan defectos de llenado sugerentes de trombos. Calibre del tronco de la arteria pulmonar alcanza 2,3 cm. La relación entre el diámetro del ventrículo derecho y el ventrículo izquierdo es menor a 1. No se observa derrame pericárdico ni derrame pleural. A nivel del parénquima pulmonar se observan opacidades reticulares, asociadas a opacidad en vidrio esmerilado, zonas de .panal de abeja y bronquiectasias por tracción, de forma bilateral de predominio derecho subpleural y basal. Múltiples adenopatias mediastínicas paratraqueales, en ventana aortopulmonar, subcarinales, paraesofágicas e hiliares El calibre de las arterias bronquiales se encuentra dentro de lo normal. Calcificaciones parietales en aorta y arterias coronarias. Lesion focal hepática en el segmento IV A con el aspecto de quiste. Calcificaciones en el conducto cistico que impresionan corresponder a cálculos calcificados.
Impresión: Examen negativo para TEP. Enfermedad pulmonar intersticial de aspecto fibrotico que impresiona de patrón tipo UIP. Adenopatías mediastínicas de aspecto inespecífico. Quiste hepático. Colelitiasis.